Descripción de hallazgos:
Árbol traqueobronquial principal permeable. Opacidades nodulares centrolobulillares en vidrio esmerilado en segmentos basales del lóbulo inferior izquierdo, mayores en el segmento basal posterior. No se observa foco de condensación ni nódulos sospechosos. Nódulo poligonal de 9 mm en el segmento basal lateral del lóbulo inferior izquierdo (imagen 221), puede corresponder a linfonodo intrapulmonar. Leve enfisema paraseptal y centrolobulillar. No se observa derrame pleural ni pericárdico. Corazón de tamaño normal. Ateromatosis cálcica coronaria, de aorta y de vasos supraaorticos. Stents coronarios. Finas calcificaciones en los velos de la válvula aórtica. No se observan linfonodos mediastínicos mayores de 10 mm. En el esqueleto torácico no se observan lesiones óseas destructivas. Cambio degenerativos en columna dorsal. Nódulo tiroideo izquierdo de 6 mm. Calcificación vesicular, que puede corresponder a litiasis o a vesícula en porcelana. Leve dilatación de la vía biliar extrahepática hasta 9 mm.

Impresión diagnóstica:
Signos de bronquiolitis del lóbulo inferior izquierdo. Enfisema pulmonar. Ateromatosis aórtica, coronaria y de vasos supraaórticos. Nódulo tiroideo izquierdo.